TC DE TÓRAX

DESCRIPCIÓN DE HALLAZGOS:
Árbol tráqueo-bronquial principal permeable. Imagen quistica de 22mm x 15mm en el lóbulo tiroideo derecho y otra de 6mm con imagen calcificada en su interior en el lóbulo tiroideo izquierdo. Grandes vasos mediastínicos calibre normal. El tronco venoso braquiocefalico izquierdo se observa estenosado en su extremo distal, lo que determina circulación colateral a traves de vena intercostal superior izquierda. Masa mediastínica de densidad homogenea y de bordes lisos paratraqueal derecha de 39mm x 35mm, sin realce con el medio de contraste. Disminución de volumen del lóbulo inferior izquierdo, con algunas densidades lineales posiblemente residuales. Imagen sugerente de adherencia pleural en el seno costofrenico lateral izquierdo. No se observa derrame pleural. No se observa linfonodos mediastínicos aumentados de tamaño. Corazón de tamaño normal.

IMPRESIÓN:
Imagenes quisticas tiroideas Masa mediastínica paratraqueal derecha de aspecto quistico.